Tomografía computada de tórax
Hallazgos: Tráquea y bronquios permeables. Secreciones traqueobronquiales. Engrosamiento bronquial bilateral mayor en los lóbulos inferiores. Disminución de volumen de ambos lóbulos inferiores y bandas atelectásicas subsegmentarias en el LID. Ascenso del hemidiafragma izquierdo y atelectasia pasiva en el lóbulo inferior adyacente. No se observan focos de condensación ni nódulos sospechosos. No se observa derrame pleural. Grandes vasos del mediastino de trayecto y calibre conservado. Placas de calcio en la pared aórtica y arterias coronarias. Corazón de tamaño normal. No se observan linfonodos hiliares o mediastínicos aumentados de tamaño. Glándula tiroides aumentada de volumen, con nódulos parcialmente delimitados en su espesor. Nódulo cutáneo anterior izquierdo de 22 mm de diámetro, de baja densidad, homogéneo.
Impresión: Signos inflamatorios bronquiales. Atelectasias basales bilaterales. Aterosclerosis aórtica y coronaria. Bocio. Nódulo cutáneo izquierdo inespecífico.